TC de tórax
Hallazgos: Examen técnicamente adecuado, con buena opacificación de la arteria pulmonar y sus ramas. Defectos de llene central de la arteria pulmonar derecha previo a su bifurcación el cual se extiende principalmente hacia ramas subsegmentarias para los lóbulos superior e inferior, compatibles con trombos. Asimismo existen otros defecto de llene de ramas subsegmentarias para el lóbulo inferior de la arteria pulmonar izquierda. Tronco de la arteria pulmonar de 23 mm de diámetro. Cámaras cardiacas con aumento de tamaño del ventrículo derecho, con relación VD/VI > 1. Resto de los vasos mediastínicos sin alteraciones. No se observan linfonodos mediastínicos aumentados de tamaño. Superficies pleurales y pericardio sin alteraciones. Árbol traqueo-bronquial principal permeable. Pulmones adecuadamente insuflados, con imagen de condensación basal izquierda en forma de cuña que no realza con el medio de contraste. Atelectasias subsegmentarias basales derechas. Nódulo de 4 mm, en la base pulmonar izquierda, de aspecto indeterminado. Esqueleto torácico sin lesiones.
Impresión: Tromboembolismo pulmonar agudo del tronco de la arteria pulmonar derecha y ramas subsegmentarias derechas e izquierdas, asociados a signos de sobrecarga ventricular derecha y focos de condensación basales que pueden corresponder a infartos pulmonares. Atelectasias basales subsegmentarias derechas. Nódulo pulmonar basal izquierdo, de tipo inespecífico.